HALLAZGOS:
Árbol traqueo-bronquial principal permeable. Pulmones adecuadamente insuflados, sin imágenes de condensación ni nódulos mayores de 5 mm. Superficies pleurales y pericardio sin alteraciones. Corazón de tamaño normal. Grandes vasos mediastínicos de trayecto y calibre normales. No se observa linfonodos mediastínicos aumentados de tamaño. Tejido tímico en mediastino anterior, posiblemente por hiperplasia y un nódulo de 9 mm de su espesor, sin cambios. Esqueleto torácico sin lesiones traumáticas ni destructivas.

IMPRESIÓN:
Examen sin evidencias de diseminación secundaria de su patología de base.